Hallazgos:
Aorta torácica aumentada de calibre en su porción ascendente y descendente, con compromiso ateromatoso difuso mixto, con placas de superficie irregular en el arco aórtico y que se extiende comprometiendo los troncos supraaórticos. Calcificaciones de músculos papilares y arterias coronarias. No se observan flaps de disección ni hematomas intramurales. Medidas de la aorta: Segmento Medida (mm) Anillo valvular aórtico 25 Porción sinusal 31 Unión sino-tubular 25 Aorta ascendente proximal 42 x 36 Aorta ascendente distal 39 x 36 Arco aórtico transverso 34 Arco aórtico distal 31 Istmo 30 Aorta descendente 38 x 40 Tronco de la arteria pulmonar de 27 mm de diámetro. Corazón aumentado de tamaño, a expensas de dilatación aneurismática apical del ventrículo izquierdo con adelgazamiento de su pared. Imagen lineal hipodensa subendocárdica visible en fases tardías. No se observan trombos intracavitarios. Linfonodos mediastínicos de tamaño normal. Superficies pleurales y pericardio sin alteraciones. Árbol traqueo-bronquial principal permeable, con engrosamiento de las paredes bronquiales. Foco de relleno alveolar, en el segmento superior del LID, de 42 mm de eje mayor, con broncograma aéreo, asociado a opacidades subsólidas de hasta 10 mm, multifocales, de predominio en lóbulos superiores. Atelectasia parcial del lóbulo medio. Leve enfisema centrolobulillar con algunos quistes enfisematosos de hasta 15 mm. Esqueleto torácico sin lesiones. Hernia diafragmática anterior, con contenido adiposo.

Impresión:
Dilatación aneurismática apical del ventrículo izquierdo, de aspecto secuelar isquémico. Dilatación de aorta torácica ascendente y descendente. Extensa ateromatosis aorto-coronaria. Foco de relleno alveolar, asociado a opacidades subsólidas, que pueden ser de origen inflamatorio o neoplásico. Se sugiere controlar. Leve enfisema pulmonar.